TC de tórax
Descripción de hallazgos: Tráquea y bronquios principales permeables. Grandes vasos mediastínicos de calibre conservado. La aorta ascendente mide 36 mm. Calcificaciones parietales de aorta torácica y de arterias coronarias. Pulmones hipoinsuflados con condensaciones y opacidades en vidrio esmerilado focales parcheadas en ambos campos pulmonares de predominio en los lóbulos superiores Moderado derrame bilateral mayor en el lado derecho. Condensación en lóbulos inferiores asociada al derrame. Leve neumotórax derecho. Leve neumomediastino. En región del mediastino superior se identifica una colección mal definida de densidad líquida con burbujas aéreas de 4.0 x 3.2 cm. La densidad del tejido mediastínico es normal. Importante enfisema de partes blandas bilaterales. Tubo de drenaje derecho con extremo en la pared torácica Linfonodos mediastínicos levemente aumentados de tamaño. Alambres de cerclaje en línea media esternal. Corazón aumentado de tamaño. Válvula protésica mitral.
Impresión: Pequeña colección residual en mediastino superior. Derrame pleural bilateral moderado. Leve neumotórax derecho. Condensaciones y opacidades en vidrio esmerilado bilaterales que pueden corresponder a edema pulmonar ocompromiso infeccioso. Tubo de drenaje fuera de la cavidad pleural.